Hallazgos: Examen técnicamente adecuado con buena opacificación de la arteria pulmonar y sus ramas. No se observan defectos de llene en árbol arterial pulmonar compatibles con trombos. Tronco de la arteria pulmonar de 23 mm. Cámaras cardíacas de tamaño conservado, con relación VD/VI menor a 1. Grandes vasos mediastínicos sin alteraciones. Placas de ateroma calcificadas aórticas. Arterias bronquiales dilatadas. No se observa linfonodos mediastínicos aumentados de tamaño. Superficies pleurales y pericárdicas sin alteraciones. Arbol tráqueo bronquial principal permeable. Persisten sin cambios las extensas opacidades en vidrio esmerilado de predominio basal y periférico que se asocian a bronquiectasias y bronquiolectasias por tracción y opacidades reticulares periféricas. No se observan imágenes de condensación. Persiste moderada dilatación del esófago torácico con mayor compromiso hacia distal, sin cambios significativos. Persisten sin cambios la moderada dilatación de la vía biliar extrahepática y la lesión hipodensa del lóbulo hepático derecho.
Impresión: Examen sin evidencias de tromboembolismo pulmonar. Enfermedad pulmonar difusa con elementos de fibrosis, secundaria a colagenopatía, sin cambios significativos en comparación a estudio previo. Moderada dilatación de esófago torácico, sin cambios significativos con respecto a estudio previo.